HALLAZGOS:
Examen técnicamente adecuado, con buena opacificación de la arteria pulmonar y sus ramas. Pequeño defecto de llene excéntrico en la rama de la arteria pulmonar para el segmento lateral del lóbulo medio, compatible con un trombo de aspecto crónico. No se observan otros defectos de llene en el árbol arterial pulmonar. Tronco de la arteria pulmonar aumentado de calibre, mide hasta 42 mm de diámetro También se observa importante dilatación de arterias pulmonares principales derecha e izquierda y de ramas para los lóbulos inferiores. Corazón aumentado de tamaño a expensas de marcada dilatación de las cámaras derechas, con desviación septal hacia la izquierda y moderado reflujo de contraste hacia las venas hepáticas. Relación VD/VI >1. Árbol traqueo-bronquial principal permeable. No se observan imágenes de condensación ni nódulos sólidos mayores de 5 mm. Patrón de atenuación en mosaico pulmonar bilateral y focos de opacidad en vidrio esmerilado en los lóbulos superiores e inferiores. Engrosamiento liso de los septos en ambos campos pulmonares. Aorta de trayecto y calibre normal. Vena cava inferior y venas hepáticas prominentes, que sugieren congestión hepática. No se observa linfonodos mediastínicos mayores de 10 mm. Esqueleto torácico sin lesiones traumáticas ni infiltrativas.

IMPRESIÓN:
Examen sin evidencia de tromboembolismo pulmonar agudo. Tromboembolismo pulmonar de aspecto crónico de una rama segmentaria del lóbulo medio, con baja carga embólica. Signos de Hipertensión pulmonar asociados a elementos sugerentes de sobrecarga ventricular derecha. Signos Edema intersticial. Las opacidades en vidrio esmerilado pueden estar en el contexto de edema o ser una manifestación propia de la hipertensión pulmonar.